TC DE TÓRAX

DESCRIPCIÓN DE HALLAZGOS:
Árbol traqueo-bronquial principal permeable. Bronquio para segmento medial del lóbulo inferior derecho nace desde el bronquio para el lóbulo medio como variante anatómica. Cisura accesoria medial del lóbulo inferior derecho. Bronquiectasia quística aislada basal posterior derecha. Pulmones adecuadamente insuflados. Nódulo sólido de contornos irregulares y tenue halo en vidrio esmerilado, de 12 x 9 mm de diámetro mayor y ubicación subpleural en el segmento basal anterior del lóbulo inferior derecho. Pequeño nódulo menor de 2 mm pericisural derecho (imagen 107). No se observan focos de condensación. Finas bandas atelectásicas en ambos lóbulos inferiores. Superficies pleurales y pericardio sin alteraciones. Corazón de tamaño normal. Calcificaciones coronarias. Grandes vasos mediastínicos de trayecto y calibre normales. No se observan linfonodos mediastínicos aumentados de tamaño. Tampoco se identifican lesiones óseas de aspecto agresivo.

IMPRESIÓN:
Nódulo en el lóbulo inferior derecho de aspecto neoplásico. Se sugiere complementar con PET/CT o biopsia. Bronquiectasia quística aislada en lóbulo inferior derecho. Ateromatosis coronaria.